Hallazgos: Árbol traqueo-bronquial principal permeable. Pulmones sin imágenes de condensación. Estabilidad en tamaño y morfología de la opacidad nodular subsólida de contornos irregulares, con un área cistoídea y pequeño componente sólido excéntrico, mide 13 mm (imagen 172). Nódulos en vidrio esmerilado de 6 mm en el segmento apical del LSD (imagen 79) y de la língula (imagen 155), nódulo sólido de 6 mm del segmento lateral del LM (imagen 211), nódulo subpleural del segmento basal posterior del LID de 5 mm (imagen263) y de la língula de 3 mm (imagen 228) de iguales características. Leve disminución de las opacidades micronodulares en vidrio esmerilado en la periferia de los lóbulos superiores, sugerentes de bronquiolitis respiratoria en relación con hábito tabáquico. No han aparecido nuevos nódulos. Superficie pleural y pericardio sin alteraciones. Corazón de tamaño normal. Algunas calcificaciones en las paredes coronarias. Grandes vasos mediastínicos de trayecto y calibre normales. No se observa linfonodos mediastínicos mayores de 10 mm. Espondilosis dorsal leve. Esqueleto torácico sin lesiones traumáticas ni infiltrativas. Nódulo de estirpe lipomatosa muscular en la pared torácica lateral derecha, posiblemente lipoma, de similares características.
Impresión: Control de nódulos pulmonares bilaterales, con opacidad nodular dominante en el LII, estables desde abril de 2017. Ateromatosis coronaria. Leve disminución de los signos de bronquiolitis respiratoria.